Informe de TC de tórax
Antecedentes: Dolor abdominal. Derrame pleural.
Descripción de hallazgos: Tráquea y bronquios permeables. Leve derrame pleural derecho y atelectasia en el lóbulo inferior adyacente al derrame y en relación a la superficie diafragmática derecha. Ascenso del hemidiafragma derecho. No se observan focos de condensación o nódulos mayores de 5 mm. Aorta torácica y arteria pulmonar de calibre conservado. Aterosclerosis aórtica y coronaria. Cambios postquirúrgicos de revascularización miocárdica. Linfonodos hiliares y mediastínicos de tamaño normal. Suturas metálicas esternales.
Impresión diagnóstica: Leve derrame pleural derecho. Atelectasia pasiva basal derecha. Aterosclerosis aórtica y coronaria.